TC de tórax
Descripción de hallazgos: Árbol tráqueo-bronquial principal permeable. Grandes vasos mediastínicos de trayecto y calibre normal. Corazón de tamaño normal. No se identifica derrame pericárdico. En el pulmón derecho, el nódulo del segmento anterior del LS se observa de leve menor tamaño y de menor densidad, en el segmento posterior del LS ha aparecido un nódulo en vidrio esmerilado que mide hasta 12 mm no visible en el examen previo, y en el lóbulo inferior los nódulos han disminuido de tamaño. En el pulmón izquierdo, el nódulo del segmento ápicoposterior del LS ha disminuido de tamaño, sin embargo se ha agregado una opacidad en vidrio esmerilado adyacente. En el lóbulo inferior el nódulo ha disminuido de tamaño. Ningún nódulo presenta cavitación. No se observa derrame pleural. No se observa linfonodos mediastínicos aumentados de tamaño.
Impresión: Control de aspergilosis pulmonar. Los nódulos visualizados en estudio están de menor tamaño. Aparición de una opacidad nodular en el LSD y otra en vidrio esmerilado en el LSI que pueden corresponder a nuevos focos inflamatorios-infecciosos.